Informe de TC de tórax
Hallazgos: Vía aérea principal traqueo-bronquial permeable. Bronquiectasias bilaterales de aspecto quístico en lo lóbulos inferiores hacia los segmentos mediales y bronquiectasias cilíndricas en la língula. Atelectasia casi completa del lóbulo medio, con bronquiectasias en su espesor, sin factor obstructivo bronquial. Patrón de atenuación en mosaico bilateral con las áreas hipoperfundidas que se acentúan con la espiración. Patrón de atenuación en mosaico que se mantienen en espiración compatible con enfermedad de pequeña vía aérea. Nódulo subsólido de 5 mm (img. 46) en LSI. Pequeña banda atelectásica en segmento língular. Nódulo pleural calcificado, adyacente a LSI. Superficie pericárdica sin alteraciones. Corazón de tamaño normal. Grandes vasos mediastínicos de calibre y trayecto normal. El tronco de la arteria pulmonar mide 21 mm. , y la aorta ascendente mide 33 mm. No se observan linfonodos mediastínicos mayores a 10 mm. Esqueleto torácico sin lesiones destructivas.
Impresión: Bronquiectasias bilaterales. Atelectasia casi completa del lóbulo medio. Signos de bronquiolitis constrictiva. Pequeño nódulo subsólido en el LSI que se sugiere controlar en 3 meses.